TC DE TÓRAX
HALLAZGOS: Árbol traqueo-bronquial principal permeable. Engrosamiento bronquial bilateral. Bronquiectasias en lóbulo superior derecho, lóbulo medio e inferior derecho con algunas imágenes de impactación mucosa de la vía aérea distal. Nódulo sólido de 7 mm en el segmento medial del lóbulo medio sin cambios. Se han agregado dos opacidades de morfología algo nodular y bordes poco definidos, una en vidrio esmerilado en situación subpleural apical derecha de 16 mm (imagen 50) y otra de 19 mm en vidrio esmerilado con imágenes puntiformes densas en el segmento basal lateral del lóbulo inferior izquierdo (imagen 185). Persisten las opacidades nodulares centrolobulillares en el lóbulo medio. Se han agregado pequeños focos de relleno y nódulos centrolobulillares en ambos lóbulos inferiores. Se mantiene sin cambios significativos el tenue retículo subpleural asociado a tenue vidrio, con algunas bronquiolectasias por tracción en la base izquierda. No se observa panalización. Mínimo enfisema paraseptal. Cambios de aspecto cicatricial pleuro-pulmonares apicales derechos y atelectasias subsegmentarias bibasales, en língula y lóbulo medio. Superficies pleurales y pericardio sin alteraciones. Corazón de tamaño normal. Placas calcificadas en las arterias coronarias. Grandes vasos mediastínicos de trayecto y calibre normales. Extensas placas ateromatosas calcificadas en aorta, ramas supraaórticas y aorta abdominal visible. No se observan linfonodos mediastínicos mayores de 10 mm. No se identifican lesiones infiltrativas evidentes en esqueleto torácico. Cambios degenerativos en columna dorsal. Anterolistesis y disminución de altura cuerpos vertebrales cervicales bajos. Hernia hiatal por deslizamiento, con ascenso de parte del cuerpo gástrico. En segmentos visibles del abdomen se observa una imagen de aspecto quístico en segmento VII hepático, la vía biliar extrahepática dilatada, un divertículo duodenal y divertículos de colon.
IMPRESIÓN: Incipientes cambios fibróticos pulmonares, sin progresión significativa. Se han agregado dos opacidades subsólidas en vidrio esmerilado apical derecha y otra mixta basal izquierda, de naturaleza indeterminada. Se sugiere controlar en 6 a 8 semanas, en particular la basal izquierda para descartar etiología neoplásica. Bronquiectasias que han aumentado levemente y signos inflamatorios de la vía aérea pequeña. Se han agregado pequeñas opacidades centrolobulillares, que pueden reflejar un proceso inflamatorio infeccioso sobreagregado. Mínimo enfisema pulmonar. Nódulo sólido en lóbulo medio, estable. Ateromatosis aortocoronaria y de troncos supraaórticos. Hernia hiatal por deslizamiento.